Informe de TC de tórax
Hallazgos: Tráquea y bronquios principales permeables. En el parénquima pulmonar no se demuestran masas, nódulos ni otras alteraciones. No observo derrame pleural. Aorta y arteria pulmonar de calibre normal, finas placas ateromatosas calcificadas en el arco aórtico. Corazón de tamaño normal, no observo alteraciones del pericardio. No se demostró adenopatías mediastínicas. Esófago torácico de características tomográficas normales.
Impresión: Examen sin hallazgos de carácter patológico.